Hallazgos:
Tráquea y bronquios fuentes permeables, de calibre normal. Persiste el nódulo del segmento lingular inferior, que mide 6 mm, sin cambios(198). No se observan nuevos nódulos. Banda atelectásica en el segmento anteromedial del lóbulo inferior izquierda. No se observan imágenes de condensación, derrame pleural ni neumotórax. Ha aparecido una opacidad pseudonodular subpleural posterior de 12 mm en el LID de aspecto benigno. No se observan linfonodos mediastínicos mayores de 10 mm. Corazón de tamaño normal. Sin derrame pericárdico. Ateromatosis calcificada en aorta, vasos supraaórticos y coronarias. Grandes vasos mediastínicos de calibre y trayecto normal. El tronco de la arteria pulmonar mide 22 mm. Esqueleto torácico sin lesiones infiltrativas. Espondilosis de columna dorsal. Colelitiasis.

Impresión diagnóstica:
Nódulo lingular inferior sin cambios.